Hallazgos: Árbol tráqueo-bronquial principal permeable. Pulmones sin sombras de consolidación. En el parénquima se observan nódulos en los siguientes segmentos: · Segmento anterior del LSD: 4 mm · Lóbulo medio: 3 mm · Apicoposterior LSI: 2 mm · Lingular inferior: 2 mm · Lateral del LII: 5 mm Linfonodo en la cisura mayor bilateral La aorta ascendente mide 34 mm y la descendente 27 mm Tronco de la arteria pulmonar principal de 35 mm, rama derecha 20 mm y rama izquierda 34 mm No se observa derrame pleural. Linfonodos mediastínicos de tamaño normal. Corazón de tamaño normal. Pericardio sin alteración. Calcificaciones de arterias coronarias.
Impresión diagnóstica: · Nódulos pulmonares de naturaleza indeterminada. · Aumento de calibre del tronco y rama izquierda de la pulmonar.